TC de tórax
Hallazgos: Árbol tráqueo-bronquial principal permeable. Pulmones poco insuflados, sin imágenes de condensación. Opacidades en vidrio esmerilado y atelectasias subsegmentarias bibasales, posiblemente por hipoinsuflación. Nódulo sólido de 6 mm en el segmento basal lateral del lóbulo inferior derecho (imagen 190). Dos nódulos sólidos de hasta 4 mm en el segmento lingular inferior (imágenes 169 y 182). Nódulo sólido subpleural poligonal de 7 mm en el segmento basal lateral del lóbulo inferior izquierdo (imagen 206) y otro en el segmento posterior del lóbulo superior derecho, pericisural (imagen 110), sugerentes de linfonodos. No se observa derrame pleural. Corazón de tamaño normal. No se observa derrame pericárdico. Grandes vasos mediastínicos de trayecto y calibre normal. No se observa linfonodos mediastínicos aumentados de tamaño. Esqueleto torácico sin lesiones traumáticas ni destructivas.
Impresión: Nódulos pulmonares bilaterales, de naturaleza indeterminada.